DESCRIPCIÓN DE HALLAZGOS: Árbol traqueo-bronquial permeable. Nódulos subpleurales en segmento basal lateral del lóbulo inferior izquierdo, de 3 y 4 mm (imagen 236 y 269), sin cambios, pueden corresponder a linfonodos intrapulmonares. Pequeño nódulo pulmonar calcificado en el lóbulo superior derecho, benigno. No observa nódulos pulmonares de aspecto sospechoso ni focos de condensación. Trazas de enfisema centrolobulillar. Superficie pleural y pericardio sin alteraciones. Corazón de tamaño normal. Grandes vasos mediastínicos de trayecto y calibre normal. Placas de ateroma calcificadas parietales aórticas. No observo linfonodos mediastínicos mayores a 10 mm. Esqueleto torácico sin lesiones destructivas. Espondilosis dorsal. Pequeños nódulos tiroideos bilaterales.
IMPRESIÓN DIAGNÓSTICA: Estudio sin evidencia de diseminación torácica. Ateromatosis aórtica. Nódulos tiroideos.